TC DE TÓRAX

HALLAZGOS:
Árbol traqueo-bronquial principal permeable. Condensación-atelectasia de los segmentos basales posteriores de ambos lóbulos inferiores. Imágenes en vidrio esmerilado en ambos lóbulos superiores. No se observa engrosamiento septal significativo. Leve enfisema paraseptal bilateral. Leve a moderado derrame pleural bilateral con extensión hacia ambas cisuras mayores. Corazón de tamaño normal. Grandes vasos mediastínicos de trayecto y calibre normales. Ateromatosis cálcica de la aorta descendente y el arco aórtico. Adenopatía subcarinal de 12mm. Esqueleto torácico sin lesiones. En cortes abdominales se observa imagen ovalada hipodensa en riñón izquierdo que pudiese corresponder a quiste.

IMPRESIÓN:
Los hallazgos descritos en los lóbulos superiores si bien son inespecíficos, pudiesen estar en el contexto de hemorragia alveolar inicial. Correlacionar con clínica y controlar. Derrame pleural bilateral. Condensación-atelectasias bibasales. Adenopatía subcarinal. Probable quiste renal izquierdo.